Hallazgos:
Vía aérea principal permeable. No se observan focos de condensación. Cambios post quirúrgicos de resección quirúrgica de nódulo pulmonar en el segmento apical del lóbulo inferior derecho. Bnadas parenquimatosas atelectásicas en el lóbulo inferior derecho subsegmentarias y en el lóbulo medio, esta última asociada a imágenes de retículo intra lobulillar y septos irregulares, de aspecto cicatricial. Nódulos pulmonares centro lobulillares en vidrio esmerilado sin cambios significativos respecto a estudio previo. Ha aparecido una lesión nodular en el sitio del nódulo resecado de 8 x 10 mm de diámetro, con un nódulo de satélite de 10 mm de diámetro. Se observa otra opacidad nodular en la región basal de 8 mm en relación a una sutura pulmonar (imagen 166). Superficie pleurales y pericardio sin alteraciones. Corazón de tamaño normal. Grandes vasos mediastínicos de calibre y trayecto conservados. El tronco de la arteria pulmonar mide 28 mm de diámetro. Reservorio de quimioterapia en región pectoral izquierda, con catéter que tiene el extremo distal en el vena innominada izquierda. Pequeñas placas de ateromas calcificadas en el arco aórtico y aorta descendente. No se observa adenopatías mediastínicas. Espondilosis dorsal. No se identifica lesiones óseas traumáticas ni infiltrativas.

Impresión diagnóstica:
Opacidad nodular en el sitio de la resección segmento apical del lóbulo inferior derecho, posiblemente neoplásico. Atelectasias subsegmentarias en el lóbulo inferior derecho y medio. Nódulos pulmonares bilaterales en vidrio esmerilado sin variaciones significativas respecto a estudio previo.